TC de tórax

Descripción de hallazgos:
Árbol traqueobronquial principal permeable. Persiste extenso patrón de relleno alveolar multifocal, con los focos de mayor tamaño en los segmentos basales de ambos lóbulos inferiores, se han agregado nuevos focos de relleno alveolar en el segmento anterior del lóbulo superior derecho. Persiste la lesión cavitaria comunicada con la vía aérea en la región medial paramediastínica del lóbulo superior derecho sin cambios significativos. No observo derrame pleural. El corazón y los grandes vasos mediastino son de calibre y trayecto normal, leve derrame pleural y derrame pericárdico de escasa cuantía. Vía venosa yugular derecha con extremo distal en aurícula derecha. Sonda enteral por esófago torácico con extremo distal a nivel gástrico. Adenopatías subcarinal de 10 mm.

Impresión diagnóstica:
Extensa consolidación multifocal bilateral, con algunos focos nuevos con respecto al estudio previo. Lesión cavitaria del lóbulo superior derecho, sin cambios significativos. Resto sin cambios.